TC de tórax

Hallazgos:
Árbol tráqueo-bronquial principal permeable. No se observan imágenes de condensación. Nódulos pulmonares de 3 mm en segmento lateral del lóbulo medio (imagen 101) y basal lateral del lóbulo inferior izquierdo (imagen 132). No se observa derrame pleural ni neumotórax. Corazón de tamaño normal. Grandes vasos mediastínicos de trayecto y calibre normal. Pequeñas placas de ateroma calcificadas en arteria subclavia izquierda. No se observa linfonodos mediastínicos aumentados de tamaño. Linfonodo hiliar derecho de 5 mm. Nódulo mamario derecho parcialmente calcificado de 25 mm.

Impresión:
Pequeños nódulos pulmonares bilaterales de carácter indeterminado. Nódulo mamario derecho parcialmente calcificado.